TC de tórax
Descripción de hallazgos: Leve artefacto de movimiento. Adecuado contraste de arteria pulmonar y ramas principales. No se observa defectos de llene sugerente de trombos. Tronco de la arteria pulmonar de calibre normal. Corazón de tamaño normal. Aorta permeable y de calibre normal. Linfonodos mediastínicos de tamaño normal. Linfonodos en cadenas mamarias internas de hasta 5 mm. Vía aérea principal permeable. Engrosamiento de las paredes bronquiales bilateral. Algunas secreciones en bronquios fuentes y fenómenos de impactación mucosa. Enfisema paraseptal y centrolobulillar bilateral, de predominio en lóbulos superiores. No se observan imágenes de condensación. Numerosas opacidades centrolobulillares pulmonares difusas bilaterales, la mayoría con distribución en árbol en brote, en mayor número en los lóbulos inferiores, especialmente basal izquierda que no estaban presentes en estudio de abril. Atelectasias subsegmentarias en lóbulos inferiores. No se observa derrame pleural ni neumotórax. Lesiones focales hipodensas hepáticas y en riñón derecho, probablemente quísticas.
Impresión diagnóstica: Examen sin evidencias de tromboembolismo pulmonar. Signos inflamatorios bronquiales y de bronquiolitis infecciosa. Leve aumento de tamaño del ventrículo derecho. Enfisema pulmonar.